HALLAZGOS: Árbol traqueo-bronquial principal permeable. No se observan imágenes de condensación ni nódulos. Enfisema paraseptal hacia el ápice derecho. Superficies pleurales y pericardio sin alteraciones. Corazón de tamaño normal. Grandes vasos mediastínicos de trayecto y calibre normales. No se observan linfonodos mediastínicos aumentados de tamaño. Esqueleto torácico sin lesiones infiltrativas.
IMPRESIÓN DIAGNÓSTICA: Examen sin hallazgos sugerentes de neumonía. Bula apical derecha.